Tomografía computada de tórax

Descripción de hallazgos:
Árbol traqueo-bronquial principal permeable. No hay presencia de imágenes de condensación. Nódulo sólido de 7 mm en el LSD (imagen69, serie 2) y de 4 mm en el LII (imagen 116), sin cambios significativos. Pequeño nódulo sólido en el segmento anterior LSD de 3 mm (imagen 132) sin variaciones. No han aparecido nuevos nódulos. Enfisema paraseptal y centrolobulillar moderado, de predominio en lóbulos superiores. Superficies pleurales y pericardio sin alteraciones. Corazón de tamaño normal. Grandes vasos mediastínicos de trayecto y calibre normales. Discreta ateromatosis cálcica en el tronco arterial braquiocefálico. No se observa linfonodos mediastínicos aumentados de tamaño. Esqueleto torácico sin lesiones traumáticas ni destructivas.

Impresión:
Nódulos pulmonares de naturaleza indeterminada, sin cambios. Moderado enfisema pulmonar.